Hallazgos: Árbol traqueo bronquial principal permeable. Opacidades en vidrio esmerilado de distribución parchada en ambos campos pulmonares, de predominio peribroncovascular, asociadas engrosamiento septal principalmente en los lóbulos superiores. Área de consolidación parcial en el segmento apical del LSD. No se observan nódulos pulmonares mayores a 5 mm. Atelectasia subsegmentaria basal izquierda asociada a leve derrame pleural ipsilateral. Corazón de tamaño normal. No se observa derrame pericárdico. Grandes vasos mediastínicos de calibre y trayecto conservados. Placas de ateroma calcificadas aórticas y de arterias coronarias. Linfonodos paratraqueales altos de hasta 9 mm y paratraqueal bajo de 10 mm. Adenopatía paracardíaca de hasta 9 mm. Nódulo tiroideo izquierdo heterogéneo y con calcificaciones gruesas centrales, de aproximadamente 18 x 12 mm. Esqueleto torácico sin lesiones infiltrativas evidentes. Leve acuñamiento anterior de T6 asociado a aumento de la cifosis dorsal. Signos de osteodistrofia renal.
Impresión: Opacidades en vidrio esmerilado bilaterales que pueden estar en contexto inflamatorio-infeccioso. Derrame pleural izquierdo leve asociado a atelectasia subsegmentaria. Nódulo tiroideo izquierdo. Se sugiere estudiar dirigidamente. Adenopatías mediastínicas superiores y paracardíaca. Ateromatosis aorto - coronaria.